TC DE TÓRAX

HALLAZGOS:
Árbol traqueo-bronquial principal permeable. Ascenso del hemidiafragma derecho y disminución de volumen en el lóbulo inferior y lóbulo medio, pasivo. Opacidades en vidrio esmerilado periféricas en el lóbulo medio y basal derecho. Opacidad con atenuación en vidrio esmerilado en el segmento basal posterior del LII (imagen 68) que mide 6,5 mm. Superficies pleurales y pericardio sin alteraciones. Corazón de tamaño normal. Grandes vasos mediastínicos de trayecto y calibre normales. Ateromatosis aortica. No se observan linfonodos mediastínicos aumentados de tamaño. Esqueleto torácico sin lesiones traumáticas ni infiltrativas evidentes.

IMPRESIÓN:
Examen sin hallazgos sugerentes de diseminación de su enfermedad en el tórax. Leve vidrio esmerilado periférico de predominio derecho, inespecífico.